TC de tórax
Hallazgos: Árbol tráqueo-bronquial principal permeable. Pulmones sin imágenes de condensación. Pequeña bula subpleural de 13 mm en el segmento lateral del lóbulo medio. Persiste nódulo en vidrio esmerilado de 5 mm en el segmento anterior del lóbulo superior derecho (imagen 52), sin cambios. Se observan algunos nódulos sólidos de hasta 4 mm bilaterales, también sin cambios. Grandes vasos mediastínicos de trayecto y calibre normal. Placas de ateroma calcificado de la arteria coronaria descendente anterior. No se observa derrame pleural. No se observa linfonodos mediastínicos aumentados de tamaño. Corazón de tamaño normal. Esqueleto torácico sin evidencia de lesiones destructivas ni infiltrativas. Pequeño foco de enostosis en el cuerpo vertebral D4. Nódulos tiroideos bilaterales, el de mayor tamaño a izquierda mide 22 mm. Disminución de la densidad hepática en forma difusa compatible con infiltración grasa. Divertículos de colon.
Impresión: Nódulos pulmonares sin cambios significativos respecto al examen previo. Ateromatosis coronaria. Nódulos tiroideos bilaterales. Esteatosis hepática. Divertículos de colon.